INFORME DE TC DE TÓRAX
DESCRIPCIÓN DE HALLAZGOS: Árbol traqueo-bronquial principal permeable. Engrosamiento reticular periférico asocia a bronquiectasias por tracción y panal congruente y ápico-basal. Algunas áreas de vidrio esmerilado con distribución en mosaico. Superficie pleural y pericárdica sin alteraciones. Corazón de tamaño conservado. Calcificación valvular aórtica. Grandes vasos mediastínicos de trayecto calibre conservado. Adenopatías mediastínicas, paratraqueales inferiores derechas de hasta 2 cm y subaórticas de 14 milímetros Pequeña hernia hiatal.
IMPRESIÓN: Enfermedad insterticial compatible con patrón UIP. La descripción de mosaico puede reflejar exacerbación o sobreinfección. Adenopatías mediastínicas, inespecíficas. Calcificación valvular aórtica. Pequeña hernia hiatal.